Tomografía computada de tórax
Hallazgos: Árbol tráqueo-bronquial principal permeable con engrosamiento parietal de bronquios principales, lobares y segmentarios. Respecto a los múltiples nódulos pulmonares compatibles con implantes secundarios, vistos en el examen anterior, prácticamente todos han aumentado de tamaño. Se observa la aparición de focos de condensación bibasales y en lobulo medio. Ha aparecido leve derrame pleural bilateral mayor a izquierda. Adenopatías paratraqueales inferiores derechas y subcarinales de hasta 24mm, sin cambios respecto a estudio previo. Adenopatías hiliares derechas con calcificaciones periféricas, sin cambios. Grandes vasos mediastínicos de trayecto y calibre normales. Aorta con placas de ateroma mixtos, con superficie irregular en su porción descendente. Corazón de tamaño normal. Mínimo derrame pericárdico. Estructura ósea sin evidencia de lesiones destructivas. Catéter venoso con extremo en la vena innominada. Aumento significativo del líquido perihepático y periesplenico en relación al examen previo.
Impresión: Compromiso metastático pulmonar secundario a primario conocido, con progresión respecto a examen previo. Aumento del tamaño de los implantes pulmonares. Focos de condensación bibasales y el lóbulo medio. Leve derrame pleural bilateral. Adenopatías mediastínicas e hiliares derechas sin cambios significativos. Ateromatosis cálcica de aorta torácica.